Tomografía computada de tórax
Descripción de hallazgos: Tubo traqueal bien situado. Secreciones en el bronquio para el lóbulo superior y bronquio intermediario. Atelectasia del lóbulo medio. Enfisema pulmonar de predominio centro lobulillar, mayor en las regiones superiores. Condensación en el segmento posterior y apical del lóbulo superior derecho. Derrame pleural bilateral mayor a derecha. Grandes vasos de configuración normal. Ateromatosis aórtica y de arterias coronarias. Corazón de tamaño normal. No se observa derrame pericárdico. Linfonodos hiliares y mediastínicos de tamaño conservado. Vías venosas en vena cava superior. Glándulas suprarrenales normales.
Impresión: Enfisema pulmonar. Atelectasia del lóbulo medio. Condensación en el lóbulo superior derecho, posiblemente una neumonía. Derrame pleural bilateral mayor a derecha. Ateromatosis aórtica y de arterias coronarias.